HALLAZGOS: Catéter de quimioterapia con su extremo distal en vena cava superior. Árbol tráqueo-bronquial principal permeable. Grandes vasos mediastínicos de trayecto normal. La arteria pulmonar mide 33 mm Pulmones bien insuflados, sin evidencias de condensación. Nódulo de 2 mm. en segmento medial del lóbulo medio, sin cambios. Nódulo de 3 mm. en segmento ápico posterior del lóbulo superior izquierdo, sin cambios. No se observan otros nódulos pulmonares de los ya descritos. Bandas atelectasicas bibasales. No se observa derrame pleural. Linfonodos mediastínicos menores a 10 mm. Corazón de tamaño normal. Formaciones quisticas redondeadas paraespinales bilaterales a nivel de T10 y T11 con contiguidad con agujeros de conjuncion.
IMPRESIÓN: Pequeños nódulos pulmonares bilaterales, sin variacion en comparacion a examen previo. Aumento de calibre de la arteria pulmonar. Quistes radiculares bilaterales.